Hallazgos: Árbol tráqueo-bronquial principal permeable. Numerosos nódulos sólidos en ambos pulmones de distintos tamaños, con aspecto de metástasis, el mayor mide 17 mm en el lóbulo inferior izquierdo. Derrame pleural bilateral, de moderado a derecha y leve a izquierda, y sin evidencia de engrosamiento o nódulos pleurales. Leve desplazamiento del mediastino hacia la izquierda y atelectasia pasiva del completa del lóbulo inferior, parcial del medio derecho y parcial del lóbulo inferior izquierdo. Corazón de tamaño normal. Pericardio sin alteraciones. Dilatación aneurismática de la aorta ascendente, mide 43 mm de diámetro. Arteria pulmonar de trayecto y calibre normales. Placas calcificadas parietales aórticas, arterias coronarias y supraorticas.. Calcificación del anillo de la válvula mitral. Hipodensidad en el lumen de la vena cava inferior, asociado a dilatación, que se inicia en su porción intra abdominal y se prolonga hasta la aurícula derecha. No se observa linfonodos mediastínicos aumentados de tamaño. Esqueleto torácico sin lesiones traumáticas ni infiltrativas evidentes. Incidentalmente se observa hígado de contornos lobulados y crecimiento de su lóbulo izquierdo, compatible con daño hepático crónico. Aspecto heterogéneo del parénquima adyacente a la vena cava que sugiere una lesión focal. Ascitis.
Impresión: Múltiples nódulos pulmonares bilaterales, compatibles con implantes secundarios. Derrame pleural bilateral, de moderada cuantía a derecha, con atelectasia pasiva de los lóbulos inferior y medio. Signos de trombosis de la vena cava inferior con extensión a la aurícula derecha. Signos de daño hepático crónico y posible lesión focal hepática derecha heterogénea que puede corresponder a una lesión neoplásica. Dilatación de la aorta ascendente.